Tomografía computada de tórax

Hallazgos:
La opacidad visible en el hemitórax derecho corresponde a secuelas de una fractura antigua en la primera costilla derecha con unión parcial, hipertrófica. No se observan nódulos pulmonares ni focos de condensación. Opacidad lineal de aspecto residual en el lóbulo superior derecho. Granuloma calcificado en el lóbulo inferior derecho. Grandes vasos de configuración y calibre conservado. Corazón de tamaño normal. No se observan linfonodos hiliares o mediastínicos aumentados de tamaño. No se visualizan adenopatías axilares o cervicales inferiores.

Impresión:
Secuelas de fractura antigua de primera costilla derecha.